Informe de TC de tórax

Descripción de hallazgos:
Árbol traqueo-bronquial principal permeable. No se observa imágenes de condensación. Nódulo pulmonar de 3 mm en el segmento apical de lóbulo superior derecho (Imagen 87), sin variación de tamaño con estudios previos. No se observa nuevos nódulos. Superficies pleurales y pericardio sin alteraciones. Corazón de tamaño normal. Grandes vasos mediastínicos de trayecto y calibre normales. Ha aparecido un linfonodo subcarinal aumentado de tamaño de 16 mm. Reservorio de quimioterapia en tejido celular subcutáneo de la región pectoral izquierda, con su extremo distal en la vena cava superior. Atrofia de los músculos de la cintura escapular a izquierda. Secuelas de fracturas costales izquierdas. Esqueleto torácico sin otras lesiones traumáticas ni destructivas evidentes.

Impresión diagnóstica:
Control nódulo pulmonar del LSD, estable. Adenopatía subcarinal, no evidente en examen previo.